Hallazgos:
Árbol traqueo-bronquial principal permeable. Engrosamiento bronquial bilateral difuso y fenómenos de impactación mucosa en lóbulos inferiores. Densidades nodulares centrolobulillares bilaterales difusas, algunas con distribución en árbol en brote en lóbulo mayores en lóbulo inferior izquierdo y lóbulo superior derecho. Pequeñas áreas de relleno alveolar periféricas en el lóbulo inferior izquierdo. Masa pulmonar sólida en LSD en segmento posterior, de bordes irregulares, que mide aproximadamente 36 x 23 x 25 mm, que compromete las estructuras broncovasculares subsegmentarias adyacentes y leve retracción pleural. Superficies pleurales con engrosamientos focales bilaterales, mayor a derecha, algunos con calcificaciones No se observa derrame pleural ni neumotórax. Corazón de tamaño normal. Calcificaciones en arterias coronarias. Grandes vasos mediastínicos de trayecto y calibre normales .Aorta ascendente mide 31 mm , aorta descendente de 23 mm y tronco de la arteria pulmonar de 21 mm. Ateromatosis difusa con placas marginales mixtas e irregularidad de la superficie, compatible con ulceración. Linfonodos mediastínicos paratraqueales inferiores derechos, subaórticos e hiliares bilaterales de hasta 9 mm. Imagen nodular hipodensa en lóbulo tiroideo derecho de 6 mm Lesiones escleróticas en 5to arco costal anterior derecho, esternón y elementos posteriores de vértebras T5 y T11. Imagen nodular en la región mamaria izquierda, con densidad adiposa y fina cápsula, de 32 mm, sugerente de lipoma.

Impresión diagnóstica:
Masa sólida de aspecto neoplásico en LSD. Pequeños focos de condensación periféricos en LII y signos de bronquiolitis bilateral. Adenopatías mediastínicas e hiliares bilaterales. Focos de engrosamiento pleural con calcificaciones bilaterales, ¿enfermedad pleural por asbesto? Lesiones escleróticas del esqueleto torácico, que podrían corresponder a implantes secundarias. Ateromatosis aortocoronaria.